Hallazgos:
Arbol tráqueo-bronquial principal permeable. No se observan imágenes de condensación ni nódulos pulmonares mayores de 4 mm. Superficies pleurales sin alteraciones. Pericardio fino. Corazón de tamaño normal. Grandes vasos mediastínicos de calibre y trayecto conservados. No se observan linfonodos mediastínicos aumentados de tamaño. Esqueleto torácico sin lesiones destructivas evidentes.

Impresión diagnóstica:
Examen sin evidencias de compromiso torácico secundario.